TC de tórax

Hallazgos:
Vía aérea principal permeable. Atelectasias subsegmentarias bibasales. No se identifica focos de condensación ni nódulos pulmonares sospechosos. Superficies pleurales y pericardio sin alteraciones. Corazón de tamaño normal. Grandes vasos mediastínicos de trayecto y calibre normales. No se observan linfonodos mediastínicos aumentados de tamaño. Fracturas del segmento lateral del 6to y 7mo arcos costales izquierdos, no desplazadas, con mínimo aumento de volumen y densidad de las partes blandas adyacentes a los focos de fracturas.

Impresión:
Fracturas no desplazadas de los arcos costales izquierdos 6to y 7mo.